Hallazgos:
Árbol traqueo-bronquial permeable. No se observa imagen de condensación. No se observa nódulos pulmonares mayores de 5 mm. Superficie pleural y pericardio sin alteración. Corazón de tamaño normal. Grandes vasos mediastínicos de calibre y trayecto normal. No se observa linfonodos mediastínicos o hiliares de tamaño mayor a 10 mm. Esqueleto sin lesiones traumáticas ni infiltrativas. Focos de enostosis en cabeza humeral izquierda y cuerpo vertebral dorsal baja.

Impresión:
Sin signos de diseminación secundaria.